Tomografía computada de tórax

Hallazgos:
Adecuada opacificación de la arteria pulmonar y de sus ramas principales. Defecto de llene central de la rama de la arteria pulmonar para el segmento basal posterior del lóbulo inferior derecho y que se extiende hacia algunas ramas subsegmentarias, asociado a dilatación vascular, de aspecto reciente. Cámaras cardíacas de tamaño normal, con adecuada relación VD / VI. En particular no se identifican signos de sobrecarga ventricular derecha. Tronco de la arteria pulmonar de calibre normal, mide 23 mm. Pericardio fino, sin derrame. No se observa derrame pleural. No se identifican adenopatías mediastínicas. Grandes vasos mediastínicos de calibre y trayecto conservados. Placas ateromatosas mixtas en arco y aorta descendente. Troncos supraaórticos permeables y de configuración habitual , con algunas placas ateromatosas mixtas en ambas subclavias. Calcificaciones en vasos coronarios. Vía aérea central principal permeable. No se identifican focos de condensación ni nódulos sospechosos. Pequeño nódulo poligonal de 4 mm en lóbulo superior derecho (imagen 127), con el aspecto de linfonodo intrapulmonar. Bandas atelectásicas basales izquierdas. Esqueleto torácico sin lesiones agresivas evidentes. Gran hernia hiatal, con ascenso del cuerpo y fondo gástrico al tórax.

Impresión:
Tromboembolismo pulmonar segmentario basal derecho de aspecto agudo, sin signos de sobrecarga ventricular derecha. Ateromatosis aortocoronaria y de vasos supraaórticos. Gran hernia hiatal.